TC de tórax
Hallazgos: Examen técnicamente adecuado, con buena opacificación de la arteria pulmonar y sus ramas. No se observan defectos de llene en el árbol arterial pulmonar compatibles con trombos. Tronco de la arteria pulmonar de 24 mm de diámetro. Cámaras cardiacas aumentadas globalmente de tamaño, con relación VD/VI < 1. Calcificación valvular aórtica. Grandes vasos mediastínicos sin alteraciones. Ateromatosis cálcica aórtica. No se observan linfonodos mediastínicos aumentados de tamaño. Superficies pleurales y pericardio sin alteraciones. Árbol traqueo-bronquial principal permeable. Defecto de llene de 10 mm en tráquea superior, que puede corresponder a secreción. Pulmones adecuadamente insuflados, sin imágenes de condensación ni nódulos sospechosos. Atelectasia parcial del segmento basal posterior derecho, de aspecto cicatricial. Esqueleto torácico sin lesiones traumáticas ni infiltrativas evidentes.
Impresión diagnóstica: Examen sin evidencias de tromboembolismo pulmonar. Aumento de tamaño global de cámaras cardiacas. Calcificación valvular aórtica.